Hallazgos: Se comprueba la existencia de un derrame pleural encapsulado en el sector basal y posterior del hemitórax derecho. Las hojas pleurales se observan engrosadas y se enriquecen con el medio de contraste. Se observa pequeño foco de condensación adyacente al derrame encapsulado posiblemente por fenómenos de atelectasia compresiva. No se observa neumotórax. Arbol traqueobronquial principal permeable. Cámaras cardiacas de tamaño normal.
Impresión: Derrame pleural derecho encapsulado. Por el engrosamiento de las hojas pleurales y el enriquecimiento con el contraste posiblemente se trata de un empiema.